Hallazgos: La colección organizada de la cavidad pleural derecha se ha resulto casi por completo, persistiendo solo leve derrame pleural asociado a engrosamiento lineal difuso de la hojas pleurales, con componente intracisural. Árbol traqueo-bronquial principal permeable. Atelectasias subsegmentarias bibasales. Enfisema severo de distribución panlobulillar y predominio en lóbulos superiores. Opacidades nodulares espiculadas agrupadas en segmento apical posterior del lóbulo superior izquierdo, que en conjunto miden aproximadamente 14 mm, y no han variado (imagen 25). En segmento posterior del lóbulo superior derecho hay dos nódulos parcialmente calcificados y una banda parenquimatosa retráctil también parcialmente calcificada, que posiblemente correspondan a secuelas de infección granulomatosa, sin cambios (imágenes 48 y 58) Leve derrame pericardico. Moderado aumento de tamaño de la aurícula izquierda, mide hasta 41 cm2. Calcificaciones en válvula tricúspide, válvula aortica y coronarias. Grandes vasos mediastínicos de trayecto y calibre normales. Leve ateromatosis aortica calcificada. La rama para segmento basal medial del lóbulo inferior derecho presenta aparente defecto que se sugiere caracterizar con angioTAC. No se observan linfonodos mediastínicos mayores de 10 mm de diámetro menor. Adenopatía de 12 mm en hilio pulmonar derecho. Tiroides heteretogenea, con calcificaciones, aumentada de tamaño a expensas del lóbulo izquierdo principalmente que mide 52 x 48 x 51 en sus principales ejes, con múltiples nódulos hipodensos, con proyecciones papilares hacia su interior de hasta 44 mm, determina disminución del diámetro coronal de la tráquea sin estenosis significativa. Nódulo suprarrenal izquierdo de 20 mm. Esqueleto torácico sin lesiones traumáticas ni infiltrativas evidentes.
Impresión: Control postquirúrgico de empiema derecho, leve derrame pleural residual asociado a engrosamiento pleural lineal. Atelectasias subsegmentarias bibasales. Defecto de llene en la rama para el segmento basal medial del LID, se sugiere caracterizar con angioTC de arterias pulmonares. Opacidades nodulares espiculadas del segmento apical del LSI, sin cambios. Severo enfisema panlobulillar. Leve derrame pericardico. Aumento moderado de tamaño de la aurícula izquierda. Calcificaciones de válvula tricúspide, aortica y placas coronarias y aorticas. Aumento de tamaño tiroideo. Se sugiere estudio dirigido. Nódulo suprarrenal izquierdo, conocido en estudios previos, probablemente un adenoma.